TC de tórax

Descripción de hallazgos:
Sospecha de tromboembolismo pulmonar. Se cuenta con tomografía de tórax del 29 marzo de 2020. Hallazgos. Adecuado contraste de la arteria pulmonar y sus ramas, no se observó defectos de llenado compatibles con trombos. Tronco de la arteria pulmonar de calibre normal. Corazón de tamaño normal, con aumento del grosor de las paredes del VI. No se observa derrame pericárdico. Aorta torácica permeable y de calibre normal. Linfonodos mediastínicos paratraqueales superiores e inferiores derechos y retrotraqueal de hasta 12 mm. No se observa derrame pleural. Sonda enteral avanzada a abdomen. Vía aérea principal permeable. Traqueostomía bien situada a 34 mm de la carina. Abundantes secreciones en el lumen de la vía aérea proximal a la traqueostomía. Focos de condensación parcheados peribroncovasculares y periféricos que comprometen todos los lóbulos pulmonares, principalmente a derecha, también hay algunos focos parcheados de vidrio esmerilado de similar distribución, sin cambios significativos respecto a examen previo. Sin lesiones óseas de carácter agresivo.

Impresión:
Sin evidencias de tromboembolismo pulmonar. Neumonía multifocal, sin cambios. Adenopatías mediastínicas derechas. Hipertrofia ventricular izquierda.